Informe de TC de tórax
Hallazgos: Tráquea y bronquios principales permeables. Disminución de volumen del lóbulo superior derecho, donde se verifica una banda densa, con enfisema paracicatricial y algunas dilataciones bronquiales. No observo nódulos pulmonares sospechosos. No observo adenopatías mediastínicos. La aorta y la arteria pulmonar son de calibre normal, calcificaciones en el arco aórtico. Corazón de tamaño conservado.
Impresión: Lesión cicatricial en el lóbulo superior derecho.